Tomografía computada de tórax

Descripción de hallazgos:
Árbol traqueo bronquial principal permeable. Pulmones adecuadamente insuflados, sin imágenes de condensación. Dos pequeños nódulos calcificados en el segmento anterior del lóbulo superior derecho y en el segmento basal anterior derecho, benignos. Pequeños nódulos centrolobulillares de 2 mm periféricos en el lóbulo inferior derecho. No se observa nódulos sospechosos. Superficies pleurales y pericardio sin alteraciones. Corazón de tamaño normal. Grandes vasos mediastínicos de trayecto y calibre normal. Algunas placas ateromatosas hipodensas con áreas calcificadas en arco aórtico y aorta descendente. No se observan linfonodos mediastínicos aumentados de tamaño. Se visualizan linfonodos paratraqueales derechos e hiliares izquierdos calcificados Esqueleto torácico sin lesiones traumáticas ni infiltrativas evidentes. Calcificaciones perihumerales derechas.

Impresión diagnóstica:
Ateromatosis aórtica.